Hallazgos: Válvula aortica con tres velos, presenta fusión parcial de sus de velos. Aorta de trayecto conservado, dilatada a nivel de la raíz, porción ascendente, arco aórtico y descendente proximal. No se observa placas de ateroma. Medidas de la aorta: Segmento Medida (mm) Anillo valvular aórtico 38 x 29 Porción sinusal 50 x 42 x41 Unión sino-tubular 44 x 41 Aorta ascendente proximal 43 x 42 Aorta ascendente distal 39 x 37 Arco aórtico transverso 35 x 33 Arco aórtico distal 35 x 32 Istmo 32 x 32 Aorta descendente 38 x 34 Aorta infradiafragmática 28 x 27 Aorta a la altura del tronco celíaco 28 x 27 Aorta a la altura de la arteria mesentérica superior 28 x 27 Aorta a la altura de las arterias renales 23 x 22 Aorta infrarrenal 22 x 22 Orígenes de los troncos supraaórticos, tronco celíaco, arteria mesentérica superior y arterias renales permeables. Tronco de la arteria pulmonar de 32 mm de diámetro. Corazón aumentado de tamaño a expensas de las cámaras izquierdas. Aumento de grosor de las paredes del VI. Arterias coronarias de origen y trayecto conservados, con calcificaciones. Linfonodos mediastínicos de tamaño normal. Superficies pleurales y pericardio sin alteraciones. Árbol traqueo-bronquial principal permeable. Pulmones adecuadamente insuflados, sin imágenes de condensación. Nódulo sólido de 3 mm en el lóbulo inferior derecho (imagen 189). No se observa nódulos sospechosos. Esqueleto torácico sin lesiones infiltrativas. En el espesor del musculo dorsal ancho izquierdo se identifica lesión con densidad adiposa de 59 x 34 x 48 mm. Pequeña hernia hiatal por deslizamiento. Nódulo suprarrenal izquierdo con densidad adiposa de 16 mm de diámetro. En el riñón derecho se observa calculo de 10 mm, 1510 UH, en el riñón izquierdo calculo de 7 mm y 1474 UH, otros 4 cálculos menores de 2 mm, todos no obstructivos.
Impresión: Válvula aortica bicúspide funcional. Dilatación de la raíz aortica, aorta ascendente, arco aórtico y aorta descendente proximal. Cardiomegalia, a expensas de cavidades izquierdas. Hipertrofia ventricular izquierda. Ateromatosis cálcica de arterias coronarias. Dilatación de la arteria pulmonar. Lesión de estirpe lipomatosa en el musculo dorsal ancho izquierdo. Mielolipoma suprarrenal izquierdo. Nefrolitiasis bilateral no obstructiva. Hernia hiatal por deslizamiento.